TOMOGRAFÍA COMPUTADA DE TÓRAX
HALLAZGOS: El pequeño nódulo de 5 mm en el plano de la cisura mayor derecha no presenta cambios de morfología ni tamaño. No han aparecido otros nódulos. No se observan focos de condensación. Superficies pleurales normales. Grandes vasos de configuración y calibre conservado. Corazón de tamaño normal. Calcificación en arteria coronaria izquierda. No se observan linfonodos hiliares o mediastínicos aumentados de tamaño.
IMPRESIÓN: Pequeño nódulo pulmonar derecho, sin cambios al comparar con estudio anterior. Ateromatosis de arterias coronarias.